Descripción de hallazgos:
Tráquea y bronquios permeables. Algunas secreciones en el lumen de la tráquea y bronquios fuentes. Leve engrosamiento bronquial e impactaciones mucosas de la vía aérea periférica. Pulmones de arquitectura conservada, no se observa condensaciones. Dos nódulos sólidos, lobulados, con imágenes aéreas en su interior, que impresionan contactar los vasos sanguíneos, ubicados en la periferia del segmento lateral del lóbulo medio de 11 mm (imagen 162) y peribroncovascular en el segmento basal lateral del lóbulo inferior derecho de 15 mm (imagen 216). Otros dos pequeños nódulos sólidos de 4 mm en el segmento basal anterior del lóbulo inferior derecho (imagen 191) y apicoposterior del lóbulo superior izquierdo (imagen 76) Tenue vidrio esmerilado periférico en la región apical derecha y peribroncovascular en la língula y lóbulo medio. No se aprecia derrame pleural ni linfonodos mayores de 10 mm. Grandes vasos mediastínicos de calibre y trayecto conservado. Placas de ateroma parcialmente calcificadas aórticas. Corazón de tamaño normal, no se observa derrame pericárdico. Calcificaciones en arterias coronarias. Esqueleto torácico sin lesiones infiltrativas. Secuela de fractura del séptimo arco costal anterior izquierdo.

Impresión:
Nódulos pulmonares bilaterales sugerentes de implantes secundarios. Focos de vidrio esmerilado en lóbulos superiores, inespecíficos, pudieran ser de origen inflamatorio. Ateromatosis aortocoronaria.